TC de tórax

Hallazgos:
Examen limitado por abundante artefactos de movimiento respiratorio e hipoinsuflación. Ascenso del hemidiafragma derecho. Árbol traqueo-bronquial principal permeable. Parénquima pulmonar sin imágenes de condensación. Tenues opacidades reticulares periféricas en el lóbulo medio y basales derechas, asociadas a mínimas bronquiolectasias e imágenes quísticas de hasta 18 mm. Dos pequeños nódulos de 2 mm en segmento superior del LII y anterior del LSD. No se observa nódulos sospechosos. Corazón de tamaño normal. No se observa derrame pericárdico. Calcificaciones coronarias. Grandes vasos mediastínicos de trayecto y calibre normales. Calcificaciones parietales aórticas. No se observan linfonodos mediastínicos aumentados de tamaño. Esqueleto torácico sin lesiones destructivas. Secuelas de fracturas costales izquierdas. Pequeña hernia hiatal por deslizamiento.

Impresión:
Leves cambios fibróticos pulmonares derechos. Ateromatosis calcificada aórtica y coronaria.